Informe de TC de tórax
Hallazgos: El cuerpo del esternón y el apéndice xifoides se observa lateralizado a derecha y en leve dextrorotación. Las uniones esternocostales son prominentes secundariamente en el lado derecho, lo que se manifiesta como asimetría en la pared. No se observan lesiones óseas destructivas ni masas Espacio retroesternal, sin alteraciones Árbol tráqueo-bronquial principal permeable. Grandes vasos mediastínicos de trayecto y calibre normal. Pulmones de estructura normal No se observa derrame pleural. Linfonodos mediastínicos sin alteraciones. Corazón de tamaño normal.